Hallazgos:
Se obtuvo moderada opacificación de la arteria pulmonar y sus ramas, no demostrando defectos de llene, ramas ocluidas ni estenóticas. Aorta torácica de calibre normal. Corazón de tamaño conservado, sin dilatacion del ventrículo derecho. Mediastino libre, sin adenopatías. No observo alteraciones del drenaje venoso pulmonar. Pulmones poco insuflados, sin evidencias de alguna alteración intersticial. Opacidad hipoventilatoria basal posterior bilateral. Quiste pulmonar aislado en la base izquierda. Tres nódulos pulmonares de menos de 4 mm en ambos campos, de aspecto indeterminado. No hay neumotórax ni neumomediastino. Escasas burbujas de neumoperitoneo.

Impresión:
Sin evidencias de trombo embolismo pulmonar actual. Nódulos pulmonares de aspecto indeterminado. Escaso neumoperitoneo en el contexto post quirúrgico.